TC de tórax

Hallazgos:
Árbol traqueo-bronquial principal permeable. Disminución del derrame pleural bilateral, siendo actualmente leve y algo mayor a derecha. Resolución parcial de la atelectasia - condensación del lóbulo inferior derecho, persistiendo compromiso subsegmentario de los segmentos basales. Se ha agregado imagen de condensación.- atelectasia en el segmento medial del lóbulo medio. También persiste la imagen de condensación atelectásica de los segmentos basales del lóbulo inferior izquierdo. Discretos focos de vidrio esmerilado asociado a engrosamiento septal liso algo más prominente en lóbulos superiores, y de discreta mayor cuantía que en el estudio previo. Se han agregado numerosas opacidades nodulares en segmentos expandidos del lóbulo inferior derecho y en el segmento superior del lóbulo inferior izquierdo. No se define neumotórax. Mínima cantidad de pericárdico, sin cambios. No se han agregado linfonodos mediastínicos aumentados de tamaño. Resto del estudio sin nuevos hallazgos de relevancia consignar.

Impresión:
Han aparecido opacidades nodulares bilaterales, de posible origen inflamatorio infeccioso. Reexpansión parcial del lóbulo inferior derecho, persistiendo algunas imágenes de condensación -atelectasia de los segmentos basales. Condensación - atelectasia parcial del lóbulo inferior izquierdo, sin cambios significativos. Han aumentado los signos de congestión pulmonar. Leve derrame pleural bilateral, de menor cuantía. Resto del estudio sin cambios.